INFORME DE TC DE TÓRAX

DESCRIPCIÓN DE HALLAZGOS:
Tráquea y bronquios principales, de calibre conservado. Leve engrosamiento bronquial bilateral. Parénquima pulmonar de estructura conservada, sin focos de condensación ni nódulos. Pequeño granuloma calcificado en el lóbulo inferior izquierdo. No se observa derrame pleural. Grandes vasos de trayecto y calibre conservado. Corazón de tamaño normal. Pericardio sin alteraciones. Linfonodos hiliares y mediastínicos de tamaño normal. En la región paravertebral superior derecha se observa un nódulo ovalado, de partes blandas de 1,9 cm de diámetro, homogéneo. Tiroides de estructura heterogénea.

IMPRESIÓN:
Sin hallazgos sugerentes de sarcoidosis pulmonar o mediastínica. Engrosamiento bronquial bilateral sugerente de cambios inflamatorios bronquiales. Nódulo sólido paravertebral derecho que podría corresponder a una lesión de la estirpe neurogénica.